DESCRIPCIÓN DE HALLAZGOS:
Vía aérea principal permeable, secreciones traqueales. Impactaciones mucosas de la vía aérea distal. No se observan focos de condensación. Finas bandas atelectásicas basales. No hay cambios significativos en los nodulillos de los lóbulos superiores. No han aparecido otros nódulos. Pequeños nódulos hipodensos tiroideos bilaterales. Grandes vasos mediastínicos permeables y de calibre normal. Calcificaciones parietales aórticas y en troncos supraaórticos. Corazón de tamaño normal. Calcificaciones coronarias. No se observa derrame pericárdico ni pleural. Cambios quirúrgicos en el esófago distal. No se observa masas adyacentes, tampoco adenopatías mediastínicas. Esófago torácico de calibre normal. Placas y tornillos en vértebras cervicales bajas. No se observan lesiones óseas de carácter infiltrativo.

IMPRESIÓN:
Ateromatosis aortocoronaria. Nódulos tiroideos.